Hallazgos:
Examen técnicamente adecuado, con adecuada opacificación de la arteria pulmonar y sus ramas. No se observa defectos de llene en el árbol arterial pulmonar compatibles con trombos. Tronco de la arteria pulmonar de calibre normal, mide 25 mm de diámetro. Cámaras cardiacas de tamaño conservado, con relación VD/VI < 1. No se observa derrame pericárdico. Grandes vasos mediastínicos sin alteraciones. Ateromatosis aórtica calcificada. No se observan linfonodos mediastínicos ni hiliares aumentados de tamaño. No se observa engrosamiento ni derrame pleural. Árbol traqueo-bronquial principal permeable. Engrosamiento difuso de las paredes bronquiales e impactaciones mucosas bilaterales. No se observa focos de condensación. Llama la atención la disminución del número de estructuras vasculares del parénquima pulmonar, especialmente en los lóbulos inferiores, ¿bronquiolitis constrictiva?. Nódulo sólido de 4 mm en el segmento basal anteromedial del lóbulo inferior izquierdo (imagen 253). Leve enfisema paraseptal en los lóbulos superiores. Esqueleto torácico sin lesiones infiltrativas evidentes. Secuela traumática en el tercer arco costal anterior derecho. Lesión quística renal izquierda de 12 mm e imagen hipodensa hepática izquierda de 13 mm de aspecto quístico.

Impresión:
Examen sin evidencias de tromboembolismo pulmonar. Leve enfisema pulmonar. Algunos signos inflamatorios bronquiales. Nódulo pulmonar derecho de naturaleza indeterminada. Ateromatosis aórtica calcificada.